Tomografía computada de tórax
Hallazgos: Vía aérea principal permeable. Dilatación y engrosamiento leve la tráquea y bronquios principales. Enfisema paraseptal substancial y leve centrolobulillar, estable. No se identifican imágenes de condensación. Opacidad nodular focal sólida subpleural en el segmento apical del lóbulo superior derecho sin cambios (imagen 102). Nódulo sólido de 7 mm (287) en el segmento basal lateral del LII, estable. Nódulos poligonales de 9 mm en segmento basal anterior de LID (imagen 305) y segmento lateral del LM (imagen 234) sin cambios. Nódulos sólidos menores de 5 mm estables. No observo nódulos nuevos. Vidrio esmerilado periférico de predominio medio-basal, asociado a lesiones quísticas en su espesor, sin cambios. Superficies pleurales y pericardio sin alteraciones. Corazón de tamaño normal. Dilatación de la aorta ascendente, mide 42 mm, sin cambios. Resto de los grandes vasos mediastínicos de calibre y trayecto conservado. Placas ateromatosas calcificadas en arco aórtico. No se observan adenopatías mediastínicas. Lesiones redondeadas hipodensas renales izquierdas, de similar tamaño. No se identifican lesiones óseas de aspecto agresivo. Hemangioma en cuerpo vertebral de T10 sin variaciones.
Impresión: Estabilidad de los nódulos pulmonares bilaterales. Enfisema pulmonar y signos de neumonía intersticial descamativa estables. Resto sin cambios significativos que consignar.